HALLAZGOS: Vía aérea central permeable. Parénquima pulmonar de volumen y arquitectura normales, no presentando imágenes de condensación o nódulos sospechosos. La superficie pleural y el pericardio no muestran alteraciones. Nódulo ovalado en la cisura izquierda de 4 mm (imagen 193) con características de linfonodo típico. Corazón y vasos mediastínicos son de calibre y trayecto normales, no se demostró adenopatías mediastínicas, hiliares ni axilares en esta modalidad. En la estructura ósea no observo lesiones destructivas. La mama izquierda exhibe un área de mayor impregnación con contraste en cuadrantes externos, que puede corresponder a la lesión primaria.
IMPRESIÓN DIAGNÓSTICA: Neoplasia mamaria, sin evidencia de diseminación torácica.